DESCRIPCIÓN DE HALLAZGOS: Árbol tráqueo bronquial principal permeable. No hay imágenes de condensación. Pequeño nódulo en lóbulo inferior derecho de 4 mm en segmento basal posterior. Enfisema pulmonar paraseptal y centrolobulillar de predominio en lóbulos superiores. Bronquiectasias quísticas en el segmento superior del LID. Superficies pleurales y pericárdicas sin alteraciones. Corazón de tamaño normal. Aorta ascendente mide 34 mm, descendente 23 mm. y tronco de la arteria pulmonar 27 mm. Dilatación aneurismática focal sacular en el cayado aórtico con un diámetro de 32 mm, sin cambios. Leve dilatación de aorta descendente a la altura de la aurícula izquierda (29 mm). Calcificaciones parietales aórticas y arterias coronarias. No se observan linfonodos mediastínicos aumentados de tamaño. Esqueleto óseo con algunas alteraciones degenerativas de cuerpos vertebrales.
IMPRESIÓN: Enfisema pulmonar. Bronquiectasias quísticas del lóbulo inferior derecho. Pequeño nódulo pulmonar derecho estable. Ateromatosis cálcica aórtica y coronaria. Dilatación sacular en el cayado aórtico.